TC DE TÓRAX

HALLAZGOS:
Árbol tráqueo-bronquial principal permeable. Grandes vasos mediastínicos de trayecto y calibre normal. Pulmones bien insuflados. Existen algunas opacidades nodulares mal definidas con densidad en vidrio esmerilado en ambos lobulos superiores, la mayor de las cuales se encuentra en segmento apical del LSD y mide aprox 10 mm. Otra de similar característica se ubica en segmento posterior del LII, mide aprox. 5mm. No se observa derrame pleural. No se observa linfonodos mediastínicos aumentados de tamaño. Corazón de tamaño normal. Nódulos mamarios, de 18 mm a derecha y 13 a izquierda.

IMPRESIÓN:
Nódulos pulmonares bilaterales de naturaleza indeterminada. Nódulos mamarios bilaterales